Informe de TC de tórax
Hallazgos: Árbol traqueo-bronquial principal permeable. No se observa focos de condensación, imágenes en vidrio esmerilado ni nódulos pulmonares de carácter sospechoso. Estabilidad en el pequeño nódulo periférico sólido de 3 mm en el lóbulo medio, inespecífico. Superficies pleurales y pericardio sin alteraciones. Grandes vasos mediastínicos de calibre conservado. Corazón de tamaño normal. No se observan linfonodos mediastínicos mayores a 10 mm. Esqueleto torácico sin lesiones traumáticas ni de aspecto agresivo. Se mantiene la disminución difusa de la densidad hepática.
Impresión diagnóstica: Estabilidad en el pequeño nódulo en lóbulo medio, de carácter inespecífico. Esteatosis hepática.